Hallazgos: Arbol traqueo-bronquial principal permeable. No se observa focos de condensación. Nódulo en cisura oblicua derecha de 6 mm (imagen 190), con características de linfonodo típico. No se observa derrame pleural ni neumotórax. Corazón de tamaño normal. Grandes vasos mediastínicos de configuración habitual. No se observa linfonodos mediastínicos aumentados de tamaño. Esqueleto óseo sin lesiones traumáticas ni destructivas.
Impresión: Nódulo pulmonar derecho de aspecto benigno (linfonodo intrapulmonar) y que no ha variado en lapso mayor a dos años.